TC de tórax

Hallazgos:
Arbol tráqueo bronquial principal permeable. Grandes vasos mediastínicos de calibre y trayecto conservado. Pulmones bien insuflados. No se observan condensaciones. Persisten sin cambios los nódulos del lóbulo superior izquierdo al comparar con examen previo. No se observan nuevos nódulos. No se observa derrame pleural ni neumotórax. Linfonodos mediastínicos de tamaño conservado. Corazón de tamaño normal. Pericardio sin alteraciones.

Impresión:
Nódulos pulmonares sin cambios.